TC de tórax
Hallazgos: Tráquea y bronquios principales permeables. Persiste masa ovalada bien delimitada en el hemitórax superior derecho, en relación al segmento posterior del lóbulo superior, que ha disminuido discretamente de tamaño respecto a examen previo, mide 7,2 cm en su eje mayor (previamente medía 7,4 cm) y actualmente no presenta imágenes de burbujas en su espesor. Han disminuido levemente de tamaño los focos de relleno alveolar del lóbulo inferior derecho. Leve derrame pleural derecho de mayor cuantía que en examen previo. Ha aparecido moderado derrame pleural izquierdo y engrosamiento pleural nodular, de hasta 13 mm. Atelectasia pasiva parcial del lóbulo inferior izquierdo. Grandes vasos mediastínicos de trayecto y calibre normal, con algunas calcificaciones parietales aórticas. Corazón aumentado de tamaño. Calcificaciones en arterias coronarias. Leve derrame pericárdico. Linfonodos mediastínicos e hiliares sin cambios. Persiste engrosamiento nodular de ambas glándulas suprarrenales, sin variaciones significativas. Moderada cantidad de líquido peritoneal, perihepático y periesplénico y nódulos omentales y peritoneales. Nódulo renal derecho espontáneamente denso de aproximadamente 21 mm. Fracturas costales bilaterales de aspecto antiguo. Aplastamiento de cuerpo vertebral T12. Numerosos nódulos
Impresión: Lesión pleural derecha compatible con hematoma, de leve menor tamaño que en examen previo. Foco de condensación en el lóbulo inferior derecho de leve menor tamaño. Leve derrame pleural derecho y moderado a izquierda, este último de reciente aparición y asociado a engrosamiento nodular de aspecto neoplásico. Moderada ascitis y nódulos oemntales y peritoneales sugerente de carcinomatosis.. Leve derrame pericárdico. Engrosamiento nodular de glándulas suprarrenales. Nódulo renal derecho de naturaleza indeterminada. Fracturas costales bilaterales antiguas y aplastamiento vertebral de T12